HALLAZGOS: Aorta torácica de calibre y trayecto conservados en todos sus segmentos. No se observa placas de ateroma calcificados. Tronco de la arteria pulmonar de 28 mm de diámetro. Corazón de tamaño normal. Superficie del pericardio sin alteraciones. No se observan adenopatías mediastínicas. Árbol traqueo-bronquial principal permeable. Pulmones sin imágenes de condensación ni nódulos sospechosos. Quiste aéreo de 10 mm en el segmento posterior del lóbulo superior derecho. Bronquiolectasias en segmentos basales del lóbulo inferior derecho asociado a una cavidad de contenido aéreo periférica en su espesor de 61 x 12 mm, de aspecto secuelar. Leve derrame pleural derecho. No se observa derrame pleural izquierdo. Fracturas costales antiguas bilaterales. Tornillos fijación transpediculares dorsales y lumbares bajos, destacando en el cuerpo vertebral T12 en el extremo distal del tornillo izquierdo un halo radiolúcido de hasta 2 mm, que puede estar en contexto de osteolisis. Luxación antero inferior glenohumeral derecha. Cage intersomático cervical inferior.
IMPRESIÓN: Cavidad residual pleuropulmonar basal derecha. Leve derrame pleural derecho. Halo radiolúcido en el extremo distal del tornillo izquierdo del cuerpo T12, que puede estar en contexto de osteolisis. Luxación glenohumeral derecha.